TC DE TÓRAX
DESCRIPCIÓN DE HALLAZGOS: Árbol tráqueo-bronquial principal permeable. Grandes vasos mediastínicos de trayecto y calibre normal. Pulmones bien insuflados, sin imágenes de condensación, Banda atelectasica subsegmentaria izquierda. No se observa derrame pleural. No se observa linfonodos mediastínicos aumentados de tamaño. Corazón de tamaño normal. En ventana osea no se observan signos de fractura.
IMPRESIÓN: Banda atelectásica subsegmentaria izquierda. Resto del examen dentro de limites normales.